Tomografía computada de tórax

Descripción de hallazgos:
Árbol traqueo bronquial principal permeable. Grandes vasos mediastínicos de trayecto calibre normal. Pulmones bien insuflados, sin imágenes de condensación, con bandas atelectásicas basales. Nódulo calcificado de 3 mm en segmento lateral del lóbulo medio sin cambios. No se observa derrame pleural ni neumotórax. Linfonodos mediastínicos de tamaño normal. Corazón de tamaño normal. No se observa derrame pericárdico. Espondilosis multisegmentaria y discopatía degenerativa.

Impresión diagnóstica:
Examen sin evidencias de diseminación intra-torácica.